TC DE TÓRAX
HALLAZGOS: Árbol tráqueo-bronquial principal permeable. Grandes vasos mediastínicos de trayecto y calibre normal. Calcificaciones parietales aórticas. Pulmones bien insuflados, sin sombras de condensación. Los nódulos descritos en examen anterior, permanecen del mismo tamaño y características tomográficas. No se observa derrame pleural. No se observa linfonodos mediastínicos aumentados de tamaño. Corazón de tamaño normal. Esqueleto torácico sin alteraciones.
IMPRESIÓN: Nódulos pulmonares de naturaleza indeterminada estables en tamaño